Tomografía computada de tórax

Hallazgos:
En el segmento anterior del lóbulo superior derecho se observa una pequeña opacidad nodular de 3 mm, que no era evidente en el examen anterior y en el segmento lateral del lóbulo inferior se observa otra de similar tamaño. No se observan focos de condensación ni signos de compromiso intersticial. Corazón de t amaño normal. Linfonodos mediastínicos de tamaño conservado. Grandes vasos de configuración y calibre normal.

Impresión diagnóstica:
Dos pequeñas opacidades nodulares de aspecto indeterminado en el pulmón derecho, que no eran evidentes en estudio anterior. Se sugiere controlar.